Tomografía computada de tórax

Descripción de hallazgos:
Árbol traqueo bronquial principal permeable. Persiste foco de condensación que compromete los segmentos apicoposterior del lóbulo superior y apical del lóbulo inferior izquierdo, con calcificaciones y dilatación bronquial en su espesor, que ha aumentando de tamaño en comparación a examen de junio del 2019. Presenta íntimo contacto con el mediastino (rodea parcialmente la aorta descendente proximal) y la pared torácica, sin signos evidentes de invasión. Han aparecido tenues opacidades en vidrio esmerilado en segmentos anterior y lingular del lóbulo superior izquierdo y en segmento apical del lóbulo superior derecho. Leve enfisema centrolobulillar. No se observa derrame pleural ni pericardico. Grandes vasos mediastínicos de calibre conservado. Ateromatosis en aorta, vasos supraaórticos y coronarias. No han aparecido linfonodos mediastínicos mayores de 10 mm. En el esqueleto torácico no se observan lesiones óseas destructivas.

Impresión diagnóstica:
Foco de condensación pulmonar izquierdo con compromiso del lóbulo superior e inferior que ha aumentado de tamaño en relación a examen del 2019. Dentro de los diagnósticos diferenciales considerar origen neoplásico y origen inflamatorio-infeccioso. Tenues focos de opacidad en vidrio esmerilado en lóbulos superiores, de aspecto inflamatorio - Infeccioso. Leve enfisema. Ateromatosis aórtica, de vasos supraaórticos y coronarias.